Informe de TC de tórax

Antecedentes:
Obs tromboembolismo pulmonar.

Descripción de hallazgos:
En el territorio vascular pulmonar se observa un defecto de llene en la arteria para el segmento basal anterior derecho, segmento basal anteromedial izquierdo, língula y segmento anterior del lóbulo superior izquierdo compatibles con trombos. Dilatación del tronco de la arteria pulmonar, mide 35 mm. Corazón aumentado de tamaño. La relación VD - VI es menor de 1. Aorta torácica de trayecto y calibre conservado. Placas de ateroma en la pared aórtica y en arterias coronarias. No se observan adenopatías hiliares o mediastínicas. Tráquea y bronquios permeables. No se observan focos de condensación. Leve derrame pleural derecho con densidad en rango líquido, sin signos de tabicación. Bandas atelectásicas adyacentes al derrame. En la región superior izquierda se observa una lesión nodular heterogénea, con densidades de tejido adiposo en su espesor, de 17 mm de diámetro, que contacta del mediastino, de contornos bien delimitados. Calcificación tiroidea izquierda. Estructura ósea sin lesiones destructivas o infiltrativas. Ascitis con distribución preferente perihepática y periesplénica. Lesión lipomatosa en la región subescapular derecha de 41 mm de diámetro.

Impresión:
Hallazgos compatibles con tromboembolismo pulmonar segmentario. Cardiomegalia. Aumento de calibre de la arteria pulmonar. Leve derrame pleural derecho. Nódulo apical izquierdo de aspecto hamartomatoso Ascitis.